Informe de TC de tórax
Descripción de hallazgos: Árbol traqueo-bronquial principal permeable. Engrosamiento de las paredes bronquiales. Densidades micronodulares mal definidas periféricas en los lóbulos superiores. Mínimo enfisema centrolobulillar bilateral. Pulmones sin imágenes de condensación. Pequeño nódulo de 3 mm en el lóbulo medio (imagen 187), posiblemente impactación mucosa. No se observa nódulos sospechosos. Otro nódulo calcificado de 4 mm, benigno. Superficies pleurales y pericardio sin alteraciones. Corazón de tamaño normal. Grandes vasos mediastínicos de trayecto y calibre normales. Placas calcificadas en arco aórtico. No se observa linfonodos mediastínicos aumentados de tamaño. Linfonodos calcificados en el hilio derecho. Esqueleto torácico sin lesiones traumáticas ni infiltrativas evidentes. Nódulos parcialmente calcificados hepáticos, el mayor en el lóbulo derecho de 16 mm. Nódulo de estirpe lipomatosa en el espesor del músculo recto abdominal izquierdo, posiblemente lipoma. Pequeñas hernias diafragmáticas posteriores con contenido adiposo
Impresión: Leve enfisema pulmonar y signos de bronquiolitis respiratoria, probablemente en relación con hábito tabáquico. Ateromatosis aortica.